TC de tórax

Hallazgos:
Tráquea y bronquios principales permeables con.engrosamiento bronquial difuso. Múltiples opacidades nodulares centrolobulillares mal definidas y extensas áreas de opacidad en vidrio esmerilado bilaterales de predominio peribroncovasculares y subpleurales, algunas confluentes con desarrollo de focos de condensación que comprometen principalmente los segmentos basales y posteriores de ambos campos pulmonares. No se identifica derrame pleural ni pericardico. Corazón de tamaño normal. Grandes vasos mediastínicos de trayecto y calibre normales. No se observan linfonodos mediastínicos mayores de 10mm. Esqueleto torácico sin lesiones traumáticas ni infiltrativas evidentes.

Impresión diagnóstica:
Múltiples opacidades centrolobulillares, en vidrio esmerilado y focos de condensación de aspecto inflamatorio infeccioso, hallazgos que dado los antecedentes pueden estar en contexto de una infección por germen oportunista.